Tomografía computada de tórax
Descripción de hallazgos: Árbol traqueo-bronquial principal permeable. Moderado enfisema paraseptal y centrolobulillar. No se observa imágenes de condensación. Pequeños nódulo pulmonar sólido de 3 mm en el segmento apical del lóbulo superior derecho (imagen 109). Pequeño nódulo de 2 mm, en el segmento lateral del lóbulo medio (imagen 244). Imagen sugerente de linfonodo en el segmento lateral del lóbulo medio (imagen 258) Superficies pleurales sin alteraciones, sin derrame. Pericardio fino. Silueta cardiaca de tamaño normal Grandes vasos mediastínicos de trayecto y calibre conservados. Moderada ateromatosis cálcica aorto-coronaria y de los vasos supraaórticos. No se observa linfonodos mediastínicos aumentados de tamaño. Esqueleto torácico sin lesiones traumáticas ni infiltrativas
Impresión: Moderado enfisema pulmonar. Pequeños nódulos pulmonares de naturaleza indeterminada. Moderada ateromatosis aorto-coronarias y de los vasos supraaórticos.